Informe de TC de tórax
Hallazgos: Tráquea y bronquios principales permeables. Enfisema, áreas nodulares peribronquiales con algunos nódulos cavitados, y dilatación de los bronquios correspondientes en los lóbulos superiores, sin cambios. Cambios posquirúrgicos en el lóbulo superior derecho (resección de nódulo), con leve engrosamiento de la cisura menor. Se observan numerosos nódulos pulmonares bilaterales, más abundantes en las bases, sin cambios. Leve derrame pleural derecho. Aorta torácica con ateromatosis más acentuada en el arco, arteria pulmonar de calibre normal. Corazón de tamaño normal. Linfonodos mediastínicos paratraqueales inferiores y subcarinales, si bien no mayores de 10 mm.
Impresión: Nódulos pulmonares de aspecto indeterminado, sin cambios. Cambios postquirúrgicos en lóbulo superior derecho. Leve derrame pleural derecho. Enfisema y lesiones de aspecto cicatricial sin cambios. Ateromatosis de la aorta torácica.